Hallazgos: Tráquea y bronquios principales permeables. No se observan focos de condensación en el parénquima pulmonar. Pequeños nódulos pulmonares bilaterales de hasta 3 mm en el lóbulo inferior izquierdo. Pleura y pericardio sin alteraciones. Corazón de tamaño normal. Grandes vasos mediastínicos de calibre y trayecto normales. Calcificación del ligamento arterioso. No se observan linfonodos mediastínicos e hiliares mayor a 10 mm. Timo sin alteraciones. Esófago de calibre y trayecto normales, sin evidencia de masas paraesofágicas. Esqueleto torácico sin lesiones destructivas. En vesícula biliar se identifican dos litiasis parcialmente calcificadas.
Impresión diagnóstica: Nódulos pulmonares bilaterales menores a 4 mm, de naturaleza indeterminada. Colelitiasis.